Tomografía computada de tórax
Hallazgos: Tráquea y bronquios fuentes permeables, de calibre normal. En el segmento basal lateral izquierdo se identifica un nódulo poligonal, que mide 8 mm (247). Engrosamiento pleuropulmonar apical bilateral, mayor a derecha. Sin condensación ni neumotórax. Derrame pleural derecho laminar. No se observa linfonodos mediastínicos mayores de 10 mm. Corazón de tamaño aumentado, por dilatación ventricular, mayor del VI. Sin derrame pericárdico. Grandes vasos mediastínicos de trayecto y calibre normal. El tronco de la arteria pulmonar mide 28 mm. Ateromatosis calcificada en aorta y coronarias. Esqueleto torácico sin lesiones infiltrativas ni traumáticas evidentes.
Impresión: Nódulo en el lóbulo inferior izquierdo de naturaleza indeterminada, Ateromatosis aortocoronaria. Cardiomegalia. Derrame pleural laminar derecho.